Informe de TC de tórax
Hallazgos: Tráquea y bronquios principales permeables. Pulmones poco insuflados, atelectasia pasiva parcial de ambos lóbulos inferiores. No se reconoce nódulos ni masas pulmonar. En el mediastino no se observan adenopatías, corazón y de vasos de calibre y trayecto normal. No se demostró adenopatías del mediastino. Derrame pleural bilateral de escasa cuantía. No observo derrame pericárdico. El esqueleto torácico presenta alteración difusa caracterizada por áreas mal delimitadas escleróticas tanto cuerpo vertebrales como en costillas.
Impresión: Derrame pleural bilateral. Alteración difusa del esqueleto, que plantea implantes secundarios.